TC de tórax

Hallazgos:
Árbol traqueo bronquial principal permeable. No se observa focos de condensación. En el segmento medial del lóbulo medio se identifica bronquiectasias cilíndricas asociadas a una opacidad de relleno alveolar periférica, asociada a algunos signos de disminución de volumen de dicho lóbulo. En el lóbulo medio, segmento lateral, se identifica nódulo subpleural, de forma poligonal de 8 mm (imagen 212), posiblemente linfonodo intrapulmonar. No se observa nódulos pulmonares sospechosos. Superficie pleural sin alteraciones. Corazón de tamaño normal. No se observa derrame pericárdico. Grandes vasos mediastínicos de calibre normal. Como variante anatómica se identifica arteria subclavia derecha aberrante. Placas de ateroma calcificadas aórticas. No se identifica linfonodos mediastínicos aumentados de tamaño. Esqueleto torácico sin lesiones óseas traumáticas ni infiltrativas evidentes. Se identifican 3 lesiones focales hepáticas con realce centrípeto nodular discontinuo, la mayor de ellas de 33 mm en el segmento II. Bajo el plano muscular de la pared torácica anterolateral izquierda se observa un nódulo bien delimitado con densidad de tejido adiposo de aproximadamente 12,4 x 8,7 cm.

Impresión:
Bronquiectasias y pequeño foco de relleno alveolar - atelectasia en el lóbulo medio. Hemangiomas hepáticos. Ateromatosis aórtica leve. Nódulo de estirpe lipomatosa en pared torácica izquierda.